Hallazgos:
Adecuada concentración del medio de contraste en tronco de arteria pulmonar y sus ramas segmentarias y subsegmentarias. No se observan dilataciones ni defectos de llene sugerentes de trombos. Aorta y vasos supraaórticos de calibre conservado y permeable. Tronco de arteria pulmonar de 18 mm. Cavidades cardíacas sin alteraciones. No se observan linfonodos mediastínicos aumentados de tamaño. Parénquima pulmonar de adecuada densidad. No se observan nódulos ni focos de condensación. No se observa derrame pleural ni neumotórax. Tráquea y bronquios principales de calibre conservado y permeable.

Impresión:
Examen negativo para trombo-embolismo pulmonar.